TC de tórax

Descripción de hallazgos:
Tráquea, bronquios centrales permeables. En el parénquima pulmonar no se observa nódulos pulmonares sospechosos, persiste un área hipodensa del parénquima pulmonar que compromete segmento anterior del lóbulo superior derecho asociado a bronquiectasias. Derrame pleural bilateral de leve cuantía. Engrosamiento difuso del esófago torácico, de aspecto edematoso. La aorta torácica se muestra elongada, tortuosa con marcada ateromatosis parietal destacando placas de superficie irregular en el arco y segmento descendente. En ventana ósea no observo signos de una lesión. Corazón aumentado de tamaño con dilatación del ventrículo izquierdo, mide 65 mm.

Impresión:
Control de neoplasia, no se encontró nódulos pulmonares. Engrosamiento esofágico difuso con aspecto de esofagitis. Acentuada ateromatosis aórtica. Derrame pleural bilateral no evidente en estudio previo. Cardiomegalia.